TC de tórax
Hallazgos: Árbol traqueo bronquial principal permeable. Sin imágenes de condensación ni nódulos pulmonares. Superficies pleural y pericárdica sin alteraciones. No se observa derrame pleural. Corazón de tamaño normal. Grandes vasos mediastínicos de calibre y trayecto normales. No se observa linfonodos mediastínicos aumentados de tamaño. Esqueleto torácico sin lesiones infiltrativas evidentes. Leve acuñamiento anterior del cuerpo vertebral de T8. Defectos condrales de los arcos costales del 6º al 8º a derecha, y del séptimo y noveno arcos izquierdos. En las imágenes de abdomen superior se observa litiasis renal derecha no obstructiva., con hundimiento relativa séptimo arco costal izquierdo
Impresión diagnóstica: Leve deformidad de la parrilla costal, con defectos condrales recién descritos. Leve acuñamiento anterior del cuerpo vertebral de T8.